Hallazgos: Árbol tráqueo-bronquial principal permeable. Grandes vasos mediastínicos de trayecto y calibre normal. Pulmones bien insuflados, sin sombras de condensación. En el pulmon derecho se identifica 4 pequeños nódulos sólidos no mayores de 3 mm de diámetro. En el pulmón izquierdo se identifica 5 pequeños nódulos no mayores de 3 mm de diámetro y 2 pequeños nódulos calcificados de 3 y 2 mm de diámetro en el lobulo inferior. No se observa derrame pleural. No se observa linfonodos mediastínicos aumentados de tamaño. Corazón de tamaño normal.
Impresión: Pequeños nódulos pulmonares, dos calcificados de aspecto benigno y los restantes de naturaleza indeterminada. Si se estima necesario controlar por imágenes, se sugiere realizar el control en un plazo no menor a 12 meses, considerando el pequeño tamaño de los nódulos.